TOMOGRAFÍA COMPUTADA DE TÓRAX
HALLAZGOS: Se logra adecuado contraste a nivel de arteria pulmonar y ramas segmentarias. No se observan defectos de llene sugerentes de trombos. Arteria pulmonar de calibre normal, mide 24 mm a nivel de la bifurcación. Cámaras cardiacas de tamaño normal, sin desviación de septo y con relación VD/VI menor a 1. Árbol tráqueo-bronquial principal permeable. Grandes vasos mediastínicos de trayecto y calibre normal. Pulmones bien insuflados, sin imágenes de condensación ni nódulos. Bandas atelectásicas bibasales. Bronquioloectasias por tracción en segmento postero medial del LID. No se observa derrame pleural. No se observa linfonodos mediastínicos aumentados de tamaño.
IMPRESIÓN: Examen negativo para tromboembolismo pulmonar.